Informe de TC de tórax
Descripción de hallazgos: Árbol tráqueo-bronquial principal permeable. Atelectasia de aspecto cicatricial en el lóbulo medio asociado a dilatación bronquial. Densidades reticulares, mayor a derecha, adyacentes a prominentes osteofitos de columna dorsal. Pequeños nódulos pulmonares (5) que miden hasta 3 mm, con mayor probabilidad un hallazgo incidental. Granulomas calcificados derechos. No se observan focos de condensación. Grandes vasos mediastínicos de trayecto y calibre normal. No se observa derrame pleural. Linfonodos mediastinicos e hiliares derechos calcificados. Corazón de tamaño normal. No se observan lesiones osteolíticas.
Impresión: Pequeños nódulos pulmonares de naturaleza indeterminada. Atelectasia cicatricial del lóbulo medio